Hallazgos:
Árbol traqueo-bronquial principal permeable. Se identifican condensaciones en el segmento lateral y posterior del lóbulo inferior izquierdo y en el segmento basal posterior del lóbulo inferior derecho. Pequeños focos de condensación periférico asociado a opacidad de vidrio esmerilado en la perfiferia del segmento apicoposterior del lóbulo superior izquierdo y en el segmento posterior del lóbulo superior derecho. No se identifican nódulos pulmonares mayores de 5 mm de diámetro. Mínimo derrame pleural izquierdo. No se reconoce derrame pericárdico. Corazón de tamaño normal. Grandes vasos mediastínicos de trayecto y calibre normales. No se observan linfonodos mediastínicos aumentados de tamaño. Esqueleto torácico sin lesiones traumáticas ni destructivas. Hernia hiatal que contiene fondo gástrico

Impresión:
Focos de condensación en ambos lóbulos inferiores sugerentes de neumonía, sugerentes para neumopatia por CoVID 19. Hernia hiatal que puede generar fenómeno de reflujo gastroesofágico Mínimo derrame pleural izquierdo